TC de tórax

Antecedentes:
Esclerodermia.

Hallazgos:
Tráquea y bronquios permeables. Opacidades lineales de aspecto cicatricial en el lóbulo superior derecho asociado a bronquiectasias distribuidas en el segmento anterior. En las regiones apicales se observan algunas opacidades irregulares periféricas de aspecto también cicatricial. Impactación mucosa de la vía aérea en el lóbulo medio y algunos bronquios del lóbulo superior izquierdo. No se observan focos de condensación ni nódulos sospechosos. No se observan signos enfermedad pulmonar intersticial. Aorta torácica y arteria pulmonar de calibre conservado. Placas de calcio en la pared aórtica y arterias coronarias. Corazón de tamaño normal. No se observan adenopatías hiliares o mediastínicas. Linfonodos cervicales inferiores y axilares normales. Dilatación esofágica, sin engrosamientos parietales. Estructura ósea sin lesiones destructivas o infiltrativas.

Impresión:
Cambios cicatriciales en el lóbulo superior derecho y bronquiectasias. Impactación mucosa en la vía aérea aislada. Dilatación esofágica.